Informe de TC de tórax
Descripción de hallazgos: Árbol tráqueo-bronquial principal permeable. Parénquima pulmonar conservado, sin imágenes de condensación ni nódulos. Grandes vasos mediastínicos de trayecto y calibre normal. No se observa linfonodos mediastínicos aumentados de tamaño. Corazón de tamaño normal. Superficies pleurales y pericardicas sin alteraciones. No se observa derrame pleural. Esqueleto torácico conservado. Reservorio subcutaneo en pared superior derecha, extremo de cateter en VCS.
Impresión: Examen sin hallazgos patológicos.